Informe de TC de tórax
Hallazgos: Árbol traqueo-bronquial principal permeable. Enfisema paraseptal y centro-lobulillar, con bulas apicales, sin cambios significativos respecto a tomografía previa. Campos pulmonares sin focos de condensación ni nódulos sospechosos. Pequeñas opacidades peribronquiales ramificadas en segmento posterior del LSD y LID, compatibles con bronquiolitis. No se observa derrame pleural. Superficies pleurales y pericardio sin alteraciones. Grandes vasos mediastínicos de trayecto normal. Dilatación de aorta ascendente, de hasta 40 mm. Placas de ateroma calcificadas aórticas. Corazón de tamaño normal. No se observan adenopatías hiliares o mediastínicas. Persisten los implantes escleróticos en columna dorsal, costillas y cintura de escapular, sin cambios significativos respecto a estudio previo. Disminución de altura del cuerpo vertebral de T2 y T5.
Impresión: Lesiones escleróticas, óseas sin cambios. Enfisema pulmonar, pequeños focos de bronquiolitis a derecha. Ateromatosis cálcica aórtica. Dilatación de aorta ascendente.